Descripción de hallazgos: Examen limitado por adquisición en espiración y artefactos de movimiento respiratorio. En estas condiciones: La tráquea y vía aérea central se observan permeables. No se observa áreas de condensación ni nódulos pulmonares. Hay atelectasia parcial de los lóbulos inferiores. No hay derrame pleural. Corazón de tamaño normal. Aorta con calcificación y ateromatosis parietal. No observo alteraciones pericárdicas. En el esófago torácico hay una sonda enteral con el extremo distal dirigido hacia el abdomen.
Impresión: Examen con importantes limitaciones técnicas, atelectasia bibasal. Ateromatosis aórtica.